TC de tórax
Descripción de hallazgos: Árbol traqueobronquial principal permeable. Leve dilatación bronquial cilíndrica difusa. No se observa focos de condensación. El pequeño nódulo en el segmento superior del lóbulo inferior derecho (imagen 163) se encuentra sin variaciones significativas. No han aparecido otros nódulos. Superficies pleurales y pericárdica sin alteraciones. Grandes vasos mediastínicos de trayecto y calibre conservado. Aorta con calcificaciones parietales. Corazón de tamaño normal. No se observa linfonodos mediastínicos aumentados de tamaño. Pequeña hernia hiatal por deslizamiento, sin cambios. Aumento de tamaño difuso de la glándula tiroides, especialmente del lóbulo derecho. Esqueleto torácico sin lesiones destructivas. Espondilosis y osteocondrosis dorsal. Imágenes hipodensas hepáticas en el segmento VI de hasta 20 mm y en el riñón izquierdo, de aspecto quístico. Nódulo con densidad líquida en el plano subcutáneo superficial de la región dorsolumbar derecha, puede corresponder a quiste de inclusión, no presenta cambios.
Impresión: Nódulo pulmonar derecho inespecífico, sin variaciones. Bocio difuso. Pequeña hernia hiatal. Ateromatosis aórtica.